INFORME DE TC DE TÓRAX
DESCRIPCIÓN DE HALLAZGOS: Aorta torácica permeable de calibre normal, en el aspecto inferior del arco se observa una imagen hipodensa alargada que protruye el lumen de aproximadamente 9 mm. No se observa defectos de llene en el árbol arterial pulmonar compatibles con trombos. Tronco de la arteria pulmonar de 25 mm de diámetro. Cámaras cardiacas de tamaño conservado, con relación VD/VI < 1. Árbol traqueo-bronquial principal permeable. No se observa focos de condensación, tampoco derrame pleural. No se observa nódulos de carácter sospechoso. Atelectasias subsegmentarias en las porciones declives de ambos campos pulmonares. No se observan linfonodos mediastínicos aumentados de tamaño. Esqueleto torácico sin lesiones.
IMPRESIÓN DIAGNÓSTICA: Pequeño trombo del arco aórtico con protrusión al lumen. Examen sin evidencias de tromboembolismo pulmonar.